Antecedentes clínicos:
Pielonefritis aguda complicada, bacteriemia.

Hallazgos:
Vía aérea principal permeable. Atelectasia parcial del lóbulo inferior derecho. Focos de vidrio esmerilado confluentes peribroncovasculares en el lóbulo superior derecho y, en menor medida, en el lóbulo medio. Leve derrame pleural derecho. Grandes vasos mediastínicos permeables y de calibre conservado. Corazón de tamaño normal, no se observa derrame pericárdico. Linfonodos mediastínicos menores de 10 mm. No se observa lesiones óseas traumáticas o destructivas.

Impresión:
Focos de vidrio esmerilado en el pulmón derecho, que pueden ser de origen inflamatorio. Atelectasia parcial del lóbulo inferior derecho. Leve derrame pleural derecho.